Hallazgos: Examen técnicamente adecuado, con buena opacificación de la arteria pulmonar y sus ramas. Defectos de llene central en las ramas para los segmentos anterior del lóbulo superior, basal anterior y basal lateral del lóbulo inferior derecho. Ausencia de opacificación de la vena yugular interna izquierda. Tronco de la arteria pulmonar de 24 mm de diámetro. Cámaras cardiacas de tamaño conservado, con relación VD/VI < 1. Grandes vasos mediastínicos sin alteraciones. No se observan linfonodos mediastínicos aumentados de tamaño. Superficies pleurales y pericardio sin alteraciones. Árbol traqueo-bronquial principal permeable. Bandas atelectásicas bibasales. Imágenes de relleno alveolar, de base pleural en que compromete los segmentos basal anterior y lateral del lóbulo inferior derecho. No se observa nódulos mayores de 6 mm. Esqueleto torácico sin lesiones. Espondilosis dorsal.
Impresión: Trombo embolismo pulmonar de aspecto agudo en las ramas para los segmentos anterior del lóbulo superior derecho, basal anterior y basal lateral del lóbulo inferior derecho. Ausencia de opacificación de la vena yugular interna izquierda que puede deberse a un trombo. Se sugiere estudio con ecografía Doppler de vasos cervicales. Imagen de relleno alveolar basal anterolateral del lóbulo inferior derecha que puede estar en contexto de infarto pulmonar. NOTA: Se avisa resultado crítico a enfermero de sala [NOMBRE], 20:37 horas.